Tomografía computada de tórax

Hallazgos:
Árbol tráqueo-bronquial principal permeable. Grandes vasos mediastínicos de trayecto y calibre normal. Pulmones bien insuflados, sin sombras de condensación . Nodulo de 2 mm de diámetro en el segmento anterior del lobulo superior derecho. Imagen quistica de pared fina subpleural de 7 mm de diámetro en el segmento superior del lobulo inferior izquierdo. No se observa derrame pleural. No se observa linfonodos mediastínicos aumentados de tamaño. Corazón de tamaño normal.

Impresión:
Pequeño quiste pulmonar inespecifico. Pequeño nodulo pulmonar del lobulo superior derecho de naturaleza indeterminada.